Informe de TC de tórax
Hallazgos: Árbol tráqueo-bronquial principal permeable. Imágenes lineales asociadas a bronquiectasias de segmentos apical derecho, de aspecto cicatricial. Escasas imágenes de enfisema centrolobulillar. Arteria pulmonar dilatada, mide 36 mm. Aorta de trayecto y calibre normal. . Múltiples calcificaciones parietales aorticas y coronarias. En fase angiográfica se logra buen contraste de aorta, no se observan defectos ni flap de disección. No se observan defectos de llene en arteria pulmonar y sus ramas. Catéter subclavio derecho, cuyo extremo se ubica en aurícula derecha. Pulmones con condensaciones bilaterales que comprometen los segmentos superiores, basales posteriores y laterales de ambos lóbulos inferiores. Imágenes de árbol en brote en lóbulo medio, compatibles con diseminación endobronquial. Pequeño nódulo pulmonar calcificado en segmento lingular inferior, benigno. No se observa derrame pleural. No se observa linfonodos mediastínicos aumentados de tamaño. Cardiomegalia global.
Impresión diagnóstica: Condensaciones de ambos lóbulos inferiores, compatible con proceso infeccioso. Enfisema pulmonar Cardiomegalia global. Signos de hipertensión pulmonar.